TC de tórax
Descripción de hallazgos: Árbol traqueo bronquial principal permeable. No se observa focos de condensación ni nódulos pulmonares sospechosos. No se observa derrame pleural. Corazón de tamaño conservado. No se observa derrame pericárdico. Grandes vasos mediastínicos de calibre y trayecto conservados. Tejido tímico en mediastino anterior, con aspecto de hiperplasia. No se observa linfonodos mediastínicos aumentados de tamaño. No se observa lesiones óseas traumáticas ni infiltrativas evidentes. Incurvación escoliótica de columna dorsal media de convexidad derecha.
Impresión: Examen sin evidencias de diseminación de primario conocido.